INFORME DE TC DE TÓRAX
ANTECEDENTES CLINICOS. Ca de colon derecho operado. Se cuenta con tomografia del 26 de junio del 2012.
IMPRESIÓN DIAGNÓSTICA: Traquea y bronquios principales permeables, de calibre conservado. No se observan nódulos ni focos de condensación. Vasos mediastinicos de calibre conservado. No se observan linfonodos mediastinicos, hiliares ni parietales aumentados de tamaño. Corazón de tamaño normal. No se observa derrame pleural ni pericárdico. Estructura ósea sin hallazgos significativos. IMPRESIÓN TOMOGRAFICA. Examen sin hallazgos patológicos.